TC de tórax
Hallazgos: Examen técnicamente adecuada con buena opacificación de la arteria pulmonar y sus ramas. No se observan defectos de llene endovasculares en el tronco arterial pulmonar. Tronco de arteria pulmonar dilatadO, que mide hasta 47 mm de diámetro. Corazón aumentado de tamaño. Relación VD VI mayor a 1. Ateromatosis calcificada de la aorta descendente. No se observa linfonodos mediastinicos aumentados de tamaño. Superficies pleurales y pericárdicas sin alteraciones. Árbol tráqueo bronquial principal permeable. Se observa extenso enfisema centrolobulillar bilateral difuso, más acentuado hacia las bases, donde se observa también grandes bulas apicales, la mayor a derecha de 6 cm, esto se acompaña de importante engrosamiento septal con un infiltrado reticular bilateral de predominio cortical y bibasal, asociado a panalizacion. Se observan múltiples nódulos sólidos en los lóbulos superior derecho, e inferior izquierdo, los cuales no presentan cambios significativos respecto del examen previo. Atelectasia del segmento parietal del lóbulo medio derecho y del segmento anterior del lóbulo inferior izquierdo. Esqueleto torácico normal.
Impresión diagnóstica: Sin evidencias de tromboembolismo pulmonar. Severo enfisema pulmonar de predominio en lóbulos superiores, asociado a fibrosis cortico basal. Nódulos pulmonares de aspecto indeterminado, sin cambios respecto a examen previo. Cardiomegalia con sobrecarga del VD asociada a signos de hipertensión pulmonar. Ateromatosis aórtica.